HALLAZGOS: Vía aérea principal permeable. No se observa focos de condensación ni nódulos pulmonares sospechosos. No se identifica derrame pleural. Grandes vasos mediastínicos permeables y de calibre conservado. Corazón de tamaño normal. No se observa derrame pericárdico. Linfonodos mediastínicos de tamaño normal. No se observa adenopatías axilares. Pequeños linfonodos hiliares de hasta 5 mm. Esqueleto torácico sin lesiones destructivas.
IMPRESIÓN: Sin hallazgos patológicos.